HALLAZGOS: Adecuado contraste de la arteria pulmonar y sus ramas principales. Defecto de llene central en rama subsegmentaria apical del lóbulo superior derecho, compatible con trombo. Tronco arterial pulmonar aumentado de calibre hasta 35 mm. Corazón de tamaño conservado, con adecuada relación entre sus cámaras. No se observa derrame pericárdico. Extensas calcificaciones en arterias coronarias. Aorta torácica de calibre normal, permeable, con placas de ateroma calcificadas parietales. Algunos linfonodos mediastínicos, no mayores de 10 mm. Tiroides heterogénea, con nódulos hipodensos, mayor a izquierda de 15 mm. Catéteres centrales derechos con extremos en vena cava superior. Sonda enteral avanzada a abdomen. Vía aérea principal permeable. Tubo traqueal con extremo distal a 18 mm de la carina. Secreciones en tráquea y bronquio fuente derecho. Focos de condensación que comprometen gran parte de los lóbulos inferiores. Algunas opacidades alveolares en el segmento posterior del lóbulo superior derecho. Mínimo enfisema paraseptal. Derrame pleural laminar bilateral. Acuñamiento del cuerpo vertebral L1. Secuelas de fracturas costales a derecha.
IMPRESIÓN DIAGNÓSTICA: Tromboembolismo pulmonar subsegmentario apical derecho de aspecto agudo. Dilatación del tronco arterial pulmonar. Ateromatosis aortocoronaria. Condensación de los lóbulos inferiores. Nódulos tiroideos.